Informe de TC de tórax

Descripción de hallazgos:
Vía aérea principal permeable. No se observa condensaciones ni nódulos pulmonares. Leve enfisema pulmonar paraseptal. Superficie pleural lisa, no se observa derrame. Tiroides levemente aumentada de tamaño, con un nódulo hipodenso a derecha. Reservorio subcutáneo en pared torácica derecha, con extremo de catéter insinuado en aurícula derecha. Grandes vasos mediastínicos permeables y de calibre normal. Corazón de tamaño normal, no se observa derrame pericárdico. No se identifica adenopatías ni lesiones óseas de carácter agresivo.

Impresión:
Sin evidencias de diseminación torácica. Enfisema pulmonar. Bocio leve y pequeño nódulo tiroideo derecho.